Tomografía computada de tórax
Hallazgos: Artefacto de movimiento respiratorio que disminuye la caliad de la imagen. Árbol traqueo-bronquial principal permeable. Pulmones hipoinsuflados. Focos de condensación en ambos lóbulos inferiores, con signos de disminución de volumen a este nivel. Opacidades en vidrio esmeriladode distribucion peribronquial que predominan en el segmento anterior del LSI. No se observan nódulos mayores a 5 mm.. Superficies pleurales y pericardio sin alteraciones. Corazón de tamaño normal. Leve dilatación del tronco de la arteria pulmonar, mide 30 mm. Restantes vasos cervicales de calibre y trayecto normales. Adenopatías mediastínicas paratraqueales inferiores, subcarinales y subaórticas de hasta 12 mm en su eje mayor. Esqueleto torácico sin lesiones traumáticas ni infiltrativas evidentes. Esteatosis hepática. Bazo aumentado de tamaño, mide 140 mm.
Impresión diagnóstica: Opacidades en vidrio esmerilado en el lóbulo superior izquierdo, sugerentes de origen inflamatorio-infeccioso. Focos de condensación bibasales de aspecto atelectásico. Aumento de calibre de la arteria pulmonar que puede estar en el contexto de una hipertensión pulmonar.